Tomografía computada de tórax

Hallazgos:
Tráquea y bronquios de calibre normal, permeables. Pequeño divertículo traqueal de 4 mm en el aspecto posterolateral derecho. No se identifican nódulos pulmonares sospechosos ni imágenes de condensación. Atelectasia subsegmentaria en segmento basal posterior del lóbulo inferior izquierdo. Superficies pleurales y pericardio sin alteraciones. Grandes vasos mediastínicos de calibre y trayecto conservados. Corazón de tamaño normal. No se identifican adenopatías mediastínicas ni axilares. Esqueleto torácico sin lesiones de aspecto destructivo ni infiltrativo evidentes.

Impresión diagnóstica:
Examen sin hallazgos patológicos significativos.